TC de tórax

Antecedentes clínicos:
Tumor de comportamiento cierto del apéndice cecal.

Hallazgos:
Vía aérea central principal permeable. No identifico imágenes de condensación ni nódulos pulmonares de aspecto sospechoso. Bandas atelectásicas en ambas bases, mayores a izquierda. Superficie pleural y pericardio sin alteraciones. Corazón de tamaño normal. Grandes vasos mediastínicos de calibre y trayecto conservados. Algunas placas ateromatosas hipodensas en arteria subclavia izquierda. No identifico adenopatías mediastínicas, axilares ni hiliares mayores de 10mm. Pequeña adenopatía retroesofágica de 9 mm. Esqueleto torácico sin lesiones agresivas.

Impresión diagnóstica:
Estudio sin evidencia de diseminación al tórax de neoplasia en estudio. Pequeña adenopatía retroesofágica, inespecífica. Leve ateromatosis de troncos vasculares supraaórticos.